TC de tórax

Hallazgos:
Árbol tráqueo-bronquial principal permeable. Escasas secreciones traqueobronquiales. Grandes vasos mediastínicos de trayecto y calibre normal. Placas de ateroma calcificados en arco aórtico. Pulmones bien insuflados, sin imágenes de condensación. Múltiples nódulos sólidos pulmonares bilaterales, de hasta 4 mm en ambos pulmones. No se observa derrame pleural. Múltiples linfonodos mediastínicos menores a 10 mm. Corazón de tamaño normal.

Impresión:
Numerosos nódulos pulmonares bilaterales menores de 5 mm, de naturaleza indeterminada. Linfonodos mediastínicos levemente aumentados de tamaño. Ateromatosis cálcica aórtica.